TC de tórax

Hallazgos:
Examen con artefactos de movimiento que degradan la calidad de la imagen. Árbol traqueo-bronquial principal permeable. Pulmones hipoinsuflados, sin nódulos sospechosos. Múltiples focos parcheados de opacidades en vidrio esmerilado y relleno alveolar bilaterales que comprometen todos los segmentos pulmonares, algo mayores a derecha, algunos con engrosamiento intralobulillar. Leve derrame pleural bilateral. Aumento global del tamaño cardiaco. Calcificación de arterias coronarias. No se observa derrame pericárdico. Grandes vasos mediastínicos de trayecto y calibre normales. Ateromatosis cálcica aórtica. No se observan linfonodos mediastínicos ni axilares aumentados de tamaño. Marcapasos en región pectoral izquierda con electrodo en ventrículo derecho. Esqueleto torácico sin lesiones infiltrativas ni traumáticas. Nódulo tiroideo derecho hipodenso de 6 mm. En porciones visibles del abdomen se observan signos de daño hepático crónico y un quiste renal derecho de 85 mm.

Impresión:
Hallazgos tomográficos altamente sugerentes de neumonía por Covid-19. Mínimo derrame pleural bilateral. Cardiomegalia global. Ateromatosis aortocoronaria. Pequeño nódulo tiroideo derecho. Daño hepático crónico. Quiste renal derecho.